TC de tórax
Descripción de hallazgos: Árbol traqueo-bronquial principal permeable. Focos de condensación y atelectasia en el segmento medial del lóbulo medio, língula y lóbulo inferior izquierdo. Derrame pleural laminar bilateral, mayor a derecha. Leve derrame pericárdico. Corazón de tamaño normal. Ateromatosis calcificada aórtica y vasos coronarios. Grandes vasos mediastínicos de trayecto y calibre normales. No se observan linfonodos mediastínicos aumentados de tamaño. Esqueleto torácico sin lesiones traumáticas ni infiltrativas evidentes.
Impresión: Focos de condensación y atelectasia del segmento medial del lóbulo medio, língula y lóbulo inferior izquierdos. Derrame pleural laminar bilateral. Leve derrame pericárdico. Ateromatosis calcificada aórtica y vasos coronarios.